TC de tórax

Descripción de hallazgos:
Examen técnicamente adecuado, con buena opacificación de la arteria pulmonar y sus ramas. No se observan defectos de llene en las ramas de la arteria pulmonar compatibles con trombos. Tronco de la arteria pulmonar de 28 mm de diámetro. Corazón de tamaño aumentado con relación VD/VI < 1. Ateromatosis calcificada coronaria derecha e izquierda. Pericardio sin alteraciones. Grandes vasos mediastínicos sin alteraciones. Ateromatosis calcificada aórtica. Como variante la carótida común izquierda e imagen del tronco braquiocefálico. No se observan linfonodos mediastínicos aumentados de tamaño. Mínimo derrame pleural bilateral, mayor derecha. No se observa neumotórax. Tráquea y bronquios principales permeables con engrosamiento bronquial de predominio derecho. Focos de relleno alveolar rodeados de vidrio esmerilado en el lóbulo superior izquierdo y en el segmento superior del lóbulo inferior. Se aprecia engrosamiento septal liso bilateral y atelectasias subsegmentarias bilaterales de predominio en lóbulos inferiores. No se observan nódulos mayores 5 mm. Esqueleto torácico sin lesiones. Hernia hiatal.

Impresión:
Examen sin evidencia de tromboembolismo pulmonar. Focos de relleno alveolar asociados a vidrio esmerilado, con epicentro lóbulo superior derecho, de aspecto inflamatorio - Infeccioso. Ateromatosis aórtica y coronaria. Mínimo derrame pleural bilateral. Corazón aumentado de tamaño. Atelectasias subsegmentarias bilaterales.